HALLAZGOS: Tráquea y bronquios principales permeables, de calibre normal, con algunas secreciones en el lumen de la tráquea. Engrosamiento del intersticio axial y periférico bilateral asociado a un hígado parcheado. Nódulos sólidos adyacentes a las cisuras de hasta 8 mm (Ej. imagen 175 y 244), con aspecto de linfonodos intrapulmonares. Sin condensación ni neumotórax. No se observa nódulos de carácter sospechoso. Derrame pleural laminar bilateral. Extensos conglomerados adenopáticos cervicales inferiores, supraclaviculares, axilares, hiliares bilaterales y en todos los grupos mediastínicos, que alcanzan hasta casi 5 cm los ganglios de mayor tamaño axilares. Corazón aumentado de tamaño a expensas de dilatación de ambas aurículas. Leve cantidad líquido pericárdico. Calcificaciones en arterias coronarias, stent en arteria CD. Imagen hipodensa en el vértice en de la orejuela izquierda de aproximadamente 16 mm. Dilatación del tronco de la arteria pulmonar, mide 37 mm. Dilatación de la aorta ascendente, mide 40 mm. Los restantes segmentos son de calibre normal. Ateromatosis calcificada de aorta y vasos supraórticos. Esqueleto torácico sin lesiones infiltrativas ni traumáticas evidentes. Cambios degenerativos de columna vertebral.
IMPRESIÓN: Numerosas adenopatías mediastínicas, cervicales, supraclaviculares y axilares bilaterales, lo que puede estar en contexto de un trastorno linfoproliferativo. Signos de edema intersticial pulmonar. Cardiomegalia secundario a dilatación biauricular. Imagen hipodensa en orejuela izquierda, que pudiera corresponder a trombo. Dilatación del tronco de la arteria pulmonar y de la aorta ascendente. Ateromatosis aortocoronaria y de vasos supraaórticos.